TC de tórax

Hallazgos:
Adecuada opacificación de la arteria pulmonar y sus ramas, sin identificar defectos de llene sugerentes de trombos. Aorta y tronco de la arteria pulmonar de calibre normal. Placas calcificadas aorticas y en vasos supra-aórticos. No se observa signos de sangrado activo, flaps de disección ni formaciones aneurismáticas en el tórax. Crecimiento de ambos atrios. Crecimiento relativo del VD (relación VD/VI > 1) y leve abombamiento del septo. Reflujo del medio de contraste hacia VCI y venas hepáticas. Calcificaciones coronarias y del anillo mitral. No se observa adenopatías mediastínicas ni hiliares. Derrame pleural bilateral leve, con atelectasia pasiva de lóbulos inferiores. Pulmones hipoinsuflados, sin imágenes de condensación ni nódulos sospechosos. Árbol traqueo-bronquial principal permeable. Fractura del manubrio esternal con desplazamiento anterior. Disminución de altura de los cuerpos vertebrales dorsales medios con leve acuñamiento anterior. Fracturas costales múltiples bilaterales de aspecto antiguo. Fractura de la 2 costilla izquierda reciente. Nódulos tiroideos. Leve cantidad de líquido periesplénico.

Impresión:
Derrame pleural bilateral leve, con atelectasia pasiva de lóbulos inferiores. Crecimiento auricular bilateral, con signos de sobrecarga ventricular derecha. Ateromatosis cálcica aorto-coronaria, de vasos supra-aorticos. Fractura esternal reciente. Fractura costal izquierda. Fracturas costales bilaterales antiguas.